TOMOGRAFÍA COMPUTADA DE TÓRAX

HALLAZGOS:
Tráquea y bronquios principales de calibre conservado y permeables. Aorta, tronco de arteria pulmonar y vasos supra-aórticos de calibre conservado y permeables. Cavidades cardiacas sin alteraciones. No se observa linfonodos mediastínicos aumentados de tamaño. Moderado a severo derrame pleural derecho con una densidad de 10 UH, que desplaza levemente el mediastino al lado contralateral. Atelectasia pasiva del lóbulo inferior derecho y parcial del lóbulo medio. Cisura de la acigos como variante anatómica. Pulmón izquierdo de densidad conservada. No se observan nódulos ni condensaciones. No hay signos de neumotórax. Fractura de la escápula derecha.

IMPRESIÓN:
Moderada a severa cantidad de derrame pleural con atelectasia pasiva de lóbulo inferior derecho y parcial de lóbulo medio.